TC de tórax
Hallazgos: Examen técnicamente adecuado, con buena opacificación de la arteria pulmonar y sus ramas. No se observan defectos de llene en el árbol arterial pulmonar compatibles con trombos. Tronco de la arteria pulmonar de 24 mm de diámetro. Relación VD/VI < 1. Ambos valores en rango normal. Grandes vasos mediastínicos sin alteraciones. Corazón de tamaño normal. No se observa derrame pericárdico. No se observan linfonodos mediastínicos aumentados de tamaño. No se observa derrame pleural. Árbol traqueo-bronquial principal permeable. Múltiples masas y nódulos pulmonares bilaterales, con aspecto de implantes neoplásicos secundarios. Signos de daño hepático crónico, con HCC quimioembolizado en el lóbulo hepático izquierdo. Moderada cantidad de líquido libre peritoneal perihepático y periesplénico. Nódulos suprarrenales izquierdos, que pueden corresponder a implantes neoplásicos secundarios. Lesiones óseas líticas a nivel de los cuerpos vertebrales C7, T1, T2 y T3, que pueden corresponder a implantes neoplásicos secundarios.
Impresión: Examen sin evidencias de tromboembolismo pulmonar. Múltiples masas y nódulos pulmonares bilaterales, con aspecto de implantes neoplásicos secundarios. Signos de daño hepático crónico, con HCC quimioembolizado en el lóbulo hepático izquierdo. Nódulos suprarrenales izquierdos, que pueden corresponder a implantes neoplásicos secundarios. Lesiones óseas líticas a nivel de los cuerpos vertebrales C7, T1, T2 y T3, que pueden corresponder a implantes neoplásicos secundarios. Moderada cantidad de líquido libre peritoneal perihepático y periesplénico.